Tomografía computada de tórax
Hallazgos: Árbol traqueo-bronquial principal permeable. Pulmones hipoinsuflados, sin imágenes de condensación ni nódulos sospechosos mayores de 6 mm. Atelectasias subsegmentarias en los segmentos posteriores, en el lóbulo medio y la língula. Opacidades en vidrio esmerilado en los segmentos basales posteriores probablemente en el contexto de hipoinsuflación. Superficies pleurales y pericardio sin alteraciones. Corazón aumentado de tamaño. Calcificaciones en arterias coronarias. Grandes vasos mediastínicos de trayecto y calibre habituales. No se observan linfonodos mediastínicos aumentados de tamaño. Fractura conminuta del tercio proximal de la clavícula derecha. Fractura lineal no desplazada a nivel del arco posterior y conminuta a nivel de la unión condroesternal de la primera costilla derecha. Fractura lineal no desplazada en el arco posterior de la tercera, cuarta, séptima y octava costillas derechas Fracturas lineales no desplazadas en el arco posterior y en segmento medio de la quinta costilla derecha. Fractura lineal no desplazada en el segmento medio de la sexta costilla derecha. Fractura conminuta con un mínimo desplazamiento del arco posterior de la novena costilla derecha Hernia hiatal por deslizamiento
Impresión: Fracturas costales múltiples, según lo descrito. Fractura conminuta de la clavícula derecha. Cardiomegalia. Calcificaciones en arterias coronarias. Hernia hiatal por deslizamiento